Informe de TC de tórax
Descripción de hallazgos: Árbol traqueo-bronquial principal permeable. Cambios post quírúrgicos de lobectomia inferior izquierda, sin lesiones adyacentes al muñón bronquial remanente. Opacidad nodular en vidrio esmerilado de 5 mm en el segmento apical del LSD (imagen 73), sin cambios de tamaño respecto estudio previo. Párrafo tenues opacidades peribronquiales en vidrio esmerilado y en el lóbulo inferior derecho, posiblemente inflamatorio. Superficies pleurales y pericardio sin alteraciones. Corazón de tamaño normal. Gran grandes vasos mediastínicos de trayecto y calibre conservado. No se observan adenopatías mediastínicas. Cambios degenerativos en columna dorsolumbar. No se observan lesiones óseas infiltrativas evidentes.
Impresión diagnóstica: Opacidad nodular en vidrio esmerilado del lóbulo superior derecho, estable. Tenues opacidades en vidrio esmerilado del lóbulo inferior derecho, posiblemente inflamatorias, se sugiere controlar.